TC de tórax
Descripción de hallazgos: Tubo traqueal con extremo distal a 45 mm de la carina. Tráquea y bronquios principales permeables. En pulmón derecho han aumentado en extensión y número las condensaciones, especialmente en lóbulo medio y lóbulo inferior. En el pulmón izquierdo las condensaciones han disminuido de tamaño y densidad, exceptuando la língula, donde han aparecido focos de relleno alveolar en el segmento inferior. Ha disminuido de volumen el derrame pleural derecho, actualmente de leve a moderada cuantía. Persiste moderado derrame pleural izquierdo. No se observa derrame pericárdico. Corazón de tamaño normal. Grandes vasos mediastínicos de calibre y trayecto normales. Placas de ateroma calcificadas en aorta, coronarias y ramas supraaórticas. Catéter venoso central yugular interno izquierdo con extremo distal en vena cava superior. Sonda enteral con extremo distal en antro gástrico. No se identifica linfonodos mediastínicos ni hiliares mayores a 10 mm. Várices periesofágicas sin cambios. Catéter tipo pigtail con extremo distal en el receso un posterolateral del espacio pleural derecho. Sin lesiones óseas destructivas.
Impresión diagnóstica: Aumento de las condensaciones del pulmón derecho. Disminución de las condensaciones pulmonares izquierdas, pero con aparición de focos de relleno alveolar en la língula. Ha disminuido el derrame pleural derecho, actualmente de leve a moderada cuantía. Derrame pleural izquierdo sin cambios. Resto sin cambios significativos.